TC de tórax

Descripción de hallazgos:
Tubo endotraqueal en bronquio fuente derecho. Atelectasia de pulmón izquierdo, lo que limita la valoración del parenquima. Parénquima pulmonar derecho sin focos de condensación. Nódulo calcificado de 4 mm en segmento posterior de lóbulo superior derecho. Pequeño quiste enfisematoso de 17 mm en el lóbulo inferior derecho. No se observa derrame pleural. Grandes vasos mediastínicos de calibre normal. Corazón de tamaño normal. Leve derrame pericárdico No se observan linfonodos mediastínicos ni hiliares aumentados de tamaño. No se observan adenopatías axilares o en las regiones inferiores del cuello. Sonda enteral avanzando por esófago hacia estomago En cortes abdominales se ve lesiones hipodensas en el higado.

Impresión:
Intubación monobronquial derecha con atelectasia de pulmón izquierdo. Leve derrame pericárdico. Lesiones hepaticas.